TOMOGRAFÍA COMPUTADA DE TÓRAX
HALLAZGOS: Árbol tráqueo bronquial principal permeable. Nódulos de hasta 3 mm, calcificados en ambos lóbulos superiores (imagen 40, 54, 97) y otro nódulo de 13 mm en el segmento superior del lóbulo inferior derecho, calcificado (imagen 181) benignos. En el lóbulo medio un pequeño nódulo solido de 2.5 mm. (Imagen 127), de aspecto indeterminado. Nódulo adosado a pleura en el segmento superior del lóbulo superior derecho de 6 mm. Superficies pleurales y pericardio sin alteraciones. Corazón de tamaño normal. Grandes vasos mediastínicos de calibre y trayecto conservados. Ateromatosis aórtica, coronaria y de vasos supraaórticos. No se identifican linfonodos mediastínicos aumentados de tamaño. No se observa lesiones óseas traumáticas ni infiltrativas.
IMPRESIÓN: Nódulo solido en el lóbulo medio, de naturaleza indeterminada. Ateromatosis aorto-coronaria y de vasos supraaórticos.